Informe de TC de tórax

Descripción de hallazgos:
Árbol traqueo bronquial principal permeable. Opacidad lineal de 8 mm en el segmento posterior del lóbulo inferior izquierdo, de aspecto residual. No se observan imágenes de condensación, tenue patron reticular periferico bibasal, indeterminado. Lesion ovalada bien circunscrita prevascular de 10 mm. , puede corresponder a adenopatia o pequeña lesion de origen timico. Ganglio calcificado en hilio derecho. Corazón de tamaño levemente aumentado, calcificación severa del anillo mitral. Derrame pericárdico de leve cuantía. Grandes vasos mediastínicos de trayecto y calibre normales. Ateromatosis calcificada de aorta y ramas supraaórticas y coronarias. No se observa derrame pleural. No se observan lesiones oseas destructivas.

Impresión:
Tenue alteración pulmonar cortical insterticial inespecifica. Adenopatía o pequeña lesión de origen timico en region prevascular. Leve derrame pericardico, signos de valvulopatia mitral.